Hallazgos: Árbol traqueobronquial principal permeable. Tenue opacidad nodular con atenuación en vidrio esmerilado en el lóbulo superior derecho (imagen 137). Nódulo pulmonar sólido de 4 mm en el segmento apicoposterior del lóbulo superior izquierdo (imagen 90). Nódulo de 3 mm en el lóbulo inferior derecho (imagen 243). Retículo pulmonar subpleural principalmente en el lóbulo medio y segmento anterior del lóbulo superior derecho asociado a bronquiectasias y bronquioloectasias por tracción, dado por cambios post actínicos. Grandes vasos mediastínicos de trayecto y calibre normal. Corazón de tamaño normal. Linfonodos mediastínicos de tamaño normal Algunos linfonodos axilares izquierdos el más grande 10 mm en su eje menor, de morfología normal y sin aspecto patológico. Espondilosis dorsal, resto del esqueleto torácico sin lesiones. En zona cervical se visualiza nódulo tiroideo de 8 mm en el lóbulo izquierdo, sin cambios.
Impresión: Pequeños nódulos pulmonares inespecíficos. Cambios post actínicos en el lóbulo medio y segmento anterior del lóbulo superior derecho.